TC de tórax
Antecedentes clínicos: Neoplasia de colon.
Descripción de hallazgos: Tráquea y bronquios: Permeables. Leve dilatación bronquial cilíndrica basal bilateral. Parénquima: Opacidades lineales y bandas atelectásicas subsegmentarias bibasales. Pleura normal. Aorta torácica: leve dilatación de aorta descendente con un con diámetro máximo de 35 mm. Placas de ateroma en la pared aórtica, algunas de ellas gruesas de contorno levemente irregular. Placas de calcio en el territorio coronario izquierdo. Arteria pulmonar de calibre conservado. Corazón normal. Linfonodos hiliares y mediastínicos dentro de límites normales. Esófago sin lesiones. Estructura ósea: Cambios degenerativos de columna dorsal. Pared torácica: Pequeña lesión lipomatosa intermuscular izquierda.
Impresión: Examen sin evidencias de diseminación torácica. Bronquiectasias cilíndricas basales. Aterosclerosis aórtica. Leve dilatación aneurismática de aorta descendente.